Tomografía computada de tórax

Hallazgos:
Árbol traqueobronquial principal permeable. No se observan focos de condensación. Nódulo sólido de 7 mm en el segmento inferior de la língula, (imagen 194). No se observa otros nódulos mayores de 3 mm. Fino retículo subpleural en el aspecto posterior de ambas bases, inespecífico, pudiera ser por decúbito. No se observa derrame pleural. Pericardio fino. Grandes vasos mediastínicos de trayecto y calibre habitual. Corazón de tamaño normal. No se observa adenopatías mediastínicas, hiliares ni axilares. Imagen nodular densa e irregular en el espesor del parénquima mamario izquierdo, con pequeñas calcificaciones en su espesor, que mide aproximadamente 15 mm, asociado a aparente retracción del plano cutáneo en el aspecto superolateral de la mama izquierda. No se observa lesiones óseas traumáticas ni infiltrativas evidentes en esqueleto torácico. Asimetría del la glándula tiroides, con lóbulo derecho de mayor tamaño.

Impresión:
Nódulo pulmonar izquierdo de naturaleza indeterminada. Lesión nodular mamaria izquierda con aparente retracción del plano cutáneo y pequeñas calcificaciones, que resulta de indispensable estudiar dirigidamente.